Tomografía computada de tórax

Hallazgos:
Arbol traqueobronquial principal permeable. Grandes vasos mediastínicos de calibre y trayecto normal. Pulmones adecuadamente insuflados sin imágenes de condensación ni nódulos. No se observan linfonodos mediastínicos aumentados de tamaño. No se observa derrame pleural ni neumotórax. Corazón de tamaño normal. En ventana ósea no se identifican lesiones líticas evidentes. Leves cambios degenerativos a nivel del manubrio esternal.

Impresión:
Examen sin hallazgos de significado patológico.